Antecedentes clínicos:
Obs neumonía, linfoma del manto en quimioterapia. Se compara con examen de 12 de julio de 2017.

Descripción de hallazgos:
Vía aérea principal permeable. Engrosamiento de paredes bronquiales. No se observa focos de condensación. Patrón reticular pulmonar bilateral periférico de predominio en lóbulos inferiores, asociado a vidrio esmerilado y escasas bronquiolectasias por tracción, sin panalización, que permanece estable respecto a examen previo. No se observa nódulos pulmonares sospechosos. Pequeños nódulos calcificados en lóbulos inferiores, benignos. No se identifica derrame pleural. Grandes vasos mediastínicos de calibre conservado. Corazón de tamaño normal. Calcificaciones coronarias. No se observa adenopatías mediastínicas, hiliares ni axilares. Reservorio en pared torácica anterior izquierdo con catéter con extremo distal en vena cava superior. Esqueleto torácico sin lesiones infiltrativas. Pequeña hernia hiatal.

Impresión:
Enfermedad pulmonar difusa con fibrosis, sin cambios significativos. Ateromatosis de arterias coronarias. Pequeña hernia hiatal.